Hallazgos: Árbol traqueo-bronquial principal permeable. La engrosamiento bronquial difuso. Enfisema centrolobulillar y paraseptal leves. No se observan imágenes de condensación. Banda atelectásica en el segmento medial del lóbulo medio. Nódulo sólido de 4 mm en segmento basal lateral del lóbulo inferior derecho (imagen 194). Nódulo calcificado de 3mm en lóbulo superior izquierdo, benigno. Superficie pleural y pericardio sin alteraciones. Corazón de tamaño conservado. Calcificaciones coronarias. Grandes vasos mediastínicos de trayecto conservado. Placas ateromatosas mixtas, con una de aspecto polipoideo en el arco aórtico y otras de superficie irregular en aorta descendente. Placas ateromatosas mixtas en vasos supraaórticos, mayores en la arteria subclavia izquierda. No se observan linfonodos mediastínicos aumentados de tamaño. No se identifican lesiones óseas traumáticas ni destructivas en el esqueleto torácico Visualización parcial de lo que impresiona corresponder a una adenopatía submentoniana derecha de 14 mm.
Impresión diagnóstica: Pequeño nódulo pulmonar derecho, de naturaleza indeterminada. Leve enfisema pulmonar. Ateromatosis aortocoronaria y de vasos supraaórticos, con placas irregulares en el arco y aorta descendente. Adenopatía submentoniana derecha, que puede ser evaluado con ecografía.